Hallazgos:
Vía aérea central permeable. Nódulo pulmonar sólido en el segmento superior del lóbulo inferior derecho (imagen 144) de 5 mm, sin cambios. No han aparecido nuevos nódulos pulmonares. No se observa focos de condensación. Trazas de enfisema centroacinar sin cambios. Superficies pleurales sin alteraciones. Corazón de tamaño normal. No se observa derrame pericárdico. Grandes vasos mediastínicos de trayecto y calibre habitual. No se observan adenopatías, hiliares ni axilares. Esqueleto óseo torácico sin lesiones de aspecto agresivo. Reservorio de quimioterapia en subcutáneo de la región pectoral derecha con extremo distal el catéter en unión cavo atrial.

Impresión:
Estabilidad del nódulo pulmonar en el lóbulo inferior derecho. Resto sin cambios.